TC de tórax
Hallazgos: Vía aérea principal permeable. No se observa focos de condensación. Opacidades triangulares subpleurales poligonales en el lóbulo inferior derecho y LM de 5 mm, posiblemente linfonodos. Nódulo sólido de 3 mm en segmento basal lateral del lóbulo inferior izquierdo. No se observa derrame pleural. Grandes vasos mediastínicos de calibre conservado. Corazón de tamaño normal. Linfonodo retrocrural derecho de 6 mm.
Impresión: Pequeño nódulo pulmonar LII, de naturaleza indeterminada.